Informe de TC de tórax

Hallazgos:
Árbol traqueo bronquial principal permeable. Pulmones adecuadamente insuflados, no se observan imágenes de condensación ni nódulos sospechosos. Superficies pleurales y pericardio sin alteraciones. Corazón de tamaño normal. Grandes vasos mediastínicos de trayectos y calibres normales. Ateromatosis cálcica de arco aórtico y aorta descendente. No se observan linfonodos hiliares ni mediastínicos aumentados de tamaño. Pequeña adenopatía epipericárdica derecha de 7 mm. Espondilosis dorsal incipiente. No se observan lesiones óseas destructivas. En segmentos visibles del cuello los se observa aumento de volumen de la glándula submaxilar derecha con realce heterogéneo que alcanza a medir 39 x 27 mm. Se observa pequeña adenopatía redondeada de 10 mm en su aspecto posterior.

Impresión:
Sin evidencia de neumonía. Adenopatía epipericárdica derecha, inespecífica. Aumento de volumen de la glándula submaxilar derecha asociada a pequeña adenopatía adyacente visible parcialmente. Se sugiere estudiar en forma dirigida. Ateromatosis aórtica.